Tomografía computada de tórax

Hallazgos:
Árbol tráqueo-bronquial principal permeable. Grandes vasos mediastínicos de trayecto y calibre normal. Corazón de tamaño normal. Pulmones bien insuflados, sin imágenes de condensación. Pequeño nódulo sólido triangular de 3 mm en segmento apicoposterior del lóbulo superior izquierdo. No se observa derrame pleural. No se observa linfonodos mediastínicos aumentados de tamaño.

Impresión:
Pequeño nódulo pulmonar en LSI, sugerente de linfonodo.